Hallazgos: Árbol traqueo bronquial principal permeable. No se observa imágenes de condensación. Nódulo subpleural de 6 mm en segmento superior del lóbulo inferior izquierdo. Opacidades lineales en lóbulo medio y lóbulos inferiores, posiblemente hipoventilatorias. No se observa derrame pleural ni neumotórax. Ateromatosis cálcica en arco aórtico. Defectos de llene intraluminales centrales en rama interlobar y ramas segmentarias arteriales pulmonares derechas sugerentes de trombos. Cámaras cardiacas de tamaño normal, sin desviación de septo y con relación VD/VI menor a 1. Linfonodos mediastínicos de tamaño normal.
Impresión: Hallazgos compatibles con tromboembolismo pulmonar derecho de aspecto reciente. Nódulo pulmonar izquierdo de naturaleza indeterminada.